HALLAZGOS: Árbol traqueo bronquial principal permeable. Gran masa mediastínica anterior, con realce heterogéneo y áreas hipodensas en su interior, sugerentes de necrosis, de mayor tamaño respecto a estudio previo, actualmente mide 126 x 165 x 155 mm en sus ejes transverso, anteroposterior y longitudinal respectivamente. La lesión engloba y comprime estructuras vasculares, en particular la arteria y venas pulmonares, y bronquiales del lóbulo superior y medio, las cuales actualmente no es posible diferenciar, generando atelectasia completa de dichos lóbulos. Desplaza estructuras vasculares y bronquiales para los segmentos basales del LID y del mediastino con compresión parcial de vasos mediastínicos y disminución del calibre de vena cava superior y del tronco venoso braquiocefalico derecho. Presenta invasión de estructuras infradiafragmáticas con compromiso del aspecto superior del hígado, de predominio segmento VIII. No se identifican focos de condensación sugerentes de neumonia. Atelectasia parcial del LID. Resto de grandes vasos mediastínicos de calibre habitual, con desplazamiento por masa mediastínica anterior. Corazón de tamaño normal. Derrame pericárdico de leve cuantia. No se observa derrame pleural significativo. Adenopatias paratraqueales superiores e inferiores bilaterales de hasta 14 mm. Adenopatias peri-esofágicas y cervicales inferiores de hasta 20 mm y adenopatías axilares derechas de hasta 22 mm. No se identifican lesiones óseas traumáticas ni infiltrativas evidentes.
IMPRESIÓN: Masa mediastínica anterior de mayor tamaño respecto a estudios anteriores, con infiltración del hígado y compresión de estructuras vasculares y bronquiales según los descrito, asociado a atelectasia completa del lóbulo superior derecho y medio, y parcial del lóbulo inferior derecho. Adenopatias mediastínicas, periesofágicas, cervicales inferiores y axilares derechas, de mayor tamaño y número respecto a examen previo. Derrame pericárdico, de leve cuantía.